Tomografía computada de tórax

Hallazgos:
Aorta ascendente tubular dilatada de 43 mm, sin variación de diámetro respecto del control tomográfico previo. Se observa dilatación de la raíz aórtica en porción sinusal de 43 mm. Unión sino tubular de 29 mm. Aórtico de 33 mm de diámetro. Emergencia convencional de los troncos vasculares supraaórticos, que se encuentran permeables. Elongación de arteria braquiocefálica. Aorta torácica descendente de 27mm, elongada. No se identifican flap de disección ni hematomas murales. Emergencia de arterias coronarias es normal. Calcificaciones en arterias coronarias. Corazón con dilatación de cavidades izquierdas, VI de 5.1 cm de diámetro diastólico. Aurícula izquierda de 26cm2. Pericardio sin lesiones.. Arteria pulmonar de calibre normal, que mide 29 mm. Tráquea y bronquios de calibre normal. No se han agregado áreas de condensación. Resolución parcial de bandas atelectásicas bibasales, con persistencia de banda atelectásica subsegmentaria en língula y LII. Pequeños nódulos de 2mm en língula y lóbulo superior estables. No hay evidencia de adenopatías. Glándula tiroides sin variación. No se han agregado lesiones óseas. Pequeños quistes corticales renales bilaterales de aspecto simple, sin cambios. Discreta hernia hiatal sin cambios.

Impresión:
Dilatación de la aorta torácica ascendente y raíz aortica, que no ha variado significativamente respecto del control previo del 25 de abril del 2018. No se han agregado flap de disección ni hematoma murales. Cardiomegalia a expensas de leve dilatación de cavidades izquierdas. Ateromatosis cálcica coronaria sin cambios. Resolución parcial de bandas atelectásicas bibasales.